Informe de TC de tórax
Hallazgos: En el hemitórax derecho ha aumentado levemente de tamaño la adenopatía de la cisura mayor y se han hecho evidentes nódulos en la superficie pleural diafragmática. Ha aparecido también leve derrame pleural derecho. En el hemitórax izquierdo se ha hecho evidente un nódulo subpleural en el segmento antero medial del lóbulo inferior, adyacente a la superficie diafragmática, de 8 mm. La adenopatía hiliar izquierda, ha aumentado levemente de tamaño, mide actualmente 1.9 cm y la adenopatía subcarinal actualmente mide 4.1 cm. Una adenopatía paratraqueal actualmente mide 1.5 cm. Los nódulos pulmonares permanecen sin variaciones. Grandes vasos de configuración y calibre normal. Corazón de tamaño conservado.
Impresión diagnóstica: Leve aumento de tamaño de las adenopatías hiliares y mediastínicas. Aparición de nódulos pleurales derechos y nódulo subpleural basal izquierdo. Leve derrame pleural derecho.